Informe de TC de tórax

Hallazgos:
Arbol tráqueo bronquial principal permeable. No hay evidencias de focos de condensación. Los nódulos pulmonares permanecen estables y algunos han disminuido levemente de tamaño. La lesión de mayor volumen del lóbulo inferior ha disminuido su componente en vidrio esmerilado y ha disminuido su tamaño, actualmente mide 25 de diámetro mayor en el eje axial y medía 31 mm. Bronquiectasias quísticas en segmento ápico posterior de lóbulo superior izquierdo sin cambios. Enfisema centrolobulillar central sin cambios No se observa derrame pleural ni derrame pericárdico. Grandes vasos mediastínicos y corazón sin cambios. Reservorio de quimioterapia ubicado en pared torácica anterior izquierda, un catéter con extremo en vena braquiocefálica izquierda no trombosada. Linfonodo supraclavicular izquierdo sin cambios. La adenopatía paraaortica derecha (retrocrural) ha disminuido levemente de tamaño. Esqueleto óseo sin lesiones destructivas. Pequeña hernia hiatal.

Impresión diagnóstica:
Disminución de tamaño de nódulos pulmonares, en particular el de mayor tamaño ubicado en el LID. Linfonodos supraclaviculares izquierdos y retrocrural derecho aumentados de tamaño, con leve disminución de volumen de este ultimo. Enfisema pulmonar y bronquiectasias quísticas del lóbulo superior izquierdo, sin cambios. Leve aumento de calibre del tronco de arteria pulmonar